Hallazgos: Árbol traqueo-bronquial principal permeable. No se identifica focos de condensación. Nódulo sólido de 4 mm en el segmento anterior del lóbulo superior derecho (imagen 112). Leve derrame pleural izquierdo, con atelectasia subsegmentaria del segmento posterior del lóbulo inferior izquierdo. Derrame pleural laminar derecho. Mínimo cantidad de líquido pericárdico. Grandes vasos mediastínicos de trayecto y calibre normales. Corazón de tamaño normal. No se identifica adenopatías mediastínicas ni hiliares. Esqueleto torácico sin lesiones de aspecto destructivo ni infiltrativo. Nódulo subcutáneo de 11 mm en el tercio superior de la pared torácica anterior, sin alteraciones del tejido circundante..
Impresión diagnóstica: Leve derrame pleural izquierdo. Pequeño nódulo pulmonar derecho, inespecífico. Nódulo subcutáneo torácico anterior, inespecífico.